TOMOGRAFÍA COMPUTADA DE TÓRAX

DESCRIPCIÓN DE HALLAZGOS:
Árbol traqueo-bronquial principal permeable. Pulmones adecuadamente insuflados, sin imágenes de condensación. Atelectasias basales subsegmentarias. Nódulo sólido de 6 mm en el segmento lingular. Nódulo sólido de 5 mm en el segmento lateral del lóbulo medio. Superficies pleurales y pericardio sin alteraciones. Corazón de tamaño normal. Grandes vasos mediastínicos de trayecto y calibre normales. Ateromatosis aórtica y de arterias coronarias. No se observan linfonodos mediastínicos aumentados de tamaño. Esqueleto torácico sin lesiones traumáticas ni infiltrativas evidentes. En los cortes de abdomen superior se observa un nodulo suprarrenal izquierdo de 18 m y -10 UH y derecho de 15 mm y -5 UH sugerentes de adenoma. Dilatación de la via biliar extrahepática hasta 18 mm sin un factor obstructivo evidente.

IMPRESIÓN:
Examen sin evidencias de fracturas costales. Nodulos pulmonares de naturaleza indeterminada. Ateromatosis aortica y de arterias coronarias. Adenoma suprarrenal bilateral.